TC de tórax
Hallazgos: Tráquea y bronquios principales permeables, de calibre normal. Numerosos focos en vidrio esmerilado algunos de ellos redondeados ubicados en todos los lóbulos, de predominio periférico. Nódulo poligonal en contacto con la cisura menor de 9 mm, con aspecto de linfonodo intrapulmonar (imagen 100). No se identifica derrame pleural ni neumotórax. No se observa linfonodos mediastínicos mayores de 10 mm. Corazón de tamaño normal. Sin derrame pericárdico. Tronco de arteria pulmonar mide 32 mm. Restantes grandes vasos mediastínicos de trayecto y calibre normal. Placas parietales calcificadas en aorta. Leve calcificación en el plano valvular aórtico. Pequeña hernia hiatal por deslizamiento.
Impresión diagnóstica: Hallazgos descritos son altamente sugerentes de neumonía por covid-19. Leve dilatación del tronco de la arteria pulmonar. Ateromatosis aortica. Esclerosis calcificada leve de la valvula aórtica. Hernia hiatal.